Informe de TC de tórax

Hallazgos:
Tráquea y bronquios principales permeables. Pulmones de volumen conservado, presentando mínimo enfisema paraseptal de predominio en lóbulos superiores. Pequeñas imágenes de impactación mucosa bronquiolar bilaterales. No observo nódulos pulmonares mayores de 4 mm. Cambios postquirúrgicos de revascularización miocárdica, moderada calcificación de aorta torácica y calcificación coronaria severa. No hay derrame pleural ni pericárdico. En las imágenes de abdomen superior se observa imágenes quísticas en las cortezas renales, y pequeños cálculos calcificados en la vesícula.

Impresión diagnóstica:
Enfisema leve. Enfermedad coronaria tratada con revascularización quirúrgica. Colelitiasis.